Hallazgos:
Árbol tráqueo-bronquial principal permeable. Grandes vasos mediastínicos de trayecto y calibre normal. Ateromatosis de arterias coronarias. Linfonodos calcificados en el mediastino. Pulmones normalmente insuflados, sin imágenes de condensación. El nódulo con atenuación en vidrio esmerilado en segmento ápico posterior ha aumentado de tamaño en la serie radiológica desde 10 mm el año 2010 a 15.5 mm en este control. El resto de los nódulos y opacidades nodulares no presentan cambios. No se observa derrame pleural. Corazón de tamaño normal. Cambios degenerativos en columna dorsal.

Impresión diagnóstica:
Nódulo en vidrio esmerilado en LSI de mayor tamaño que en exámenes previos. Dado persistencia y aumento de tamaño se sugiere considerar estudio histológico. Ateromatosis de arterias coronarias.